TOMOGRAFÍA COMPUTADA DE TÓRAX

DESCRIPCIÓN DE HALLAZGOS:
No se observan defectos de llene compatibles con trombos. Tronco de la arteria pulmonar de 28 mm de diámetro. Cámaras cardiacas de tamaño conservado, con relación VD/VI < 1. Aorta torácica de trayecto y calibre conservado. Placas de ateroma en la pared aórtica y en las arterias coronarias. Se observa el nacimiento una arteria bronquial en el cayado aórtico, dilatada, mide 2,5 mm a este nivel y se relaciona con un ovillo vascular en el mediastino que se divide en la arteria bronquial derecha e izquierda. No se observan arterias bronquiales ectópicas. Vía venosa en vena cava superior. No se observan evidentes engrosamientos parietales del esófago. En el parénquima pulmonar han aparecido numerosos nódulos sólidos de distintos tamaños, en el lóbulo superior de 4 mm (imagen 73), 4 mm y 6 mm (imagen 87), en el lóbulo medio de 5 mm ( imágenes 123 y 145), 6 mm en el lóbulo inferior (imagen 228). A izquierda de 3 mm (imagen 50), 5 mm (imagen 131). Opacidad nodular mal definida en el lóbulo inferior izquierdo de 8mm (imagen 206). No se observan linfonodos mediastínicos aumentados de tamaño. Superficies pleurales y pericardio sin alteraciones. Finas bandas atelectásicas basales. Árbol traqueo-bronquial principal permeable. Esqueleto torácico sin lesiones infiltrativas ni traumáticas evidentes.

IMPRESIÓN:
Aparición de nódulos pulmonares sólidos, compatibles con compromiso secundario de primario conocido. Dilatación de arterias bronquiales. Ateromatosis cálcica aortica.